TC de tórax
Hallazgos: Se logra adecuado contraste a nivel de arteria pulmonar y ramas segmentarias. Se observa defecto de llene central que dilata la arteria para el segmento basal anterior del lóbulo inferior derecho compatible con trombosis. El tronco de la arteria pulmonar es de 31 mm de diámetro. Cámaras cardiacas de tamaño normal, sin desviación de septo y con relación VD/VI menor a 1. Grandes vasos mediastínicos de trayecto habitual. Ateromatosis aortico-coronaria. No se observa derrame pleural. Pericardio fino. Linfonodo paratraqueal superior derecho de 11 mm. Condensación y vidrio esmerilado en el segmento basal anterior del lóbulo inferior derecho que es de forma triangular con base pleural y vértice hacia el hilio, sugerente de infarto pulmonar. Nódulo pulmonar solido de 8 mm en el segmento basal lateral del lóbulo inferior izquierdo (imagen 201) y linfonodo hiliar derecho calcificado. Linfonodo intrapulmonar de 6 mm en la cisura mayor derecha (imagen157). No se observan otros nódulos pulmonares mayores de 5 mm de diámetro. Atelectasias lineales en la lingula y segmento basal medial derecho. Árbol tráqueo-bronquial principal permeable. Tiroides aumentada de tamaño Hernia hiatal y cambios postquirúrgicos de gastrectomía. Cambios degenerativos de la columna dorsal. No se observan lesiones óseas traumáticas ni destructivas en el esqueleto torácico. En las zonas visibles del abdomen destaca nódulo suprarrenal izquierdo de 25 mm.
Impresión: Tromboembolismo pulmonar agudo segmentario asociado a infarto pulmonar del segmento basal anterior del lóbulo inferior derecho. Dilatación de la arteria pulmonar que puede estar en el contexto de hipertensión pulmonar. Nódulo pulmonar solido en el lóbulo inferior izquierdo, indeterminado. Adenopatía paratraqueal derecha. Ateromatosis aórtico-coronaria Bocio. Nódulo suprarrenal izquierdo de naturaleza indeterminada. Hernia hiatal.